TC de tórax

Hallazgos:
Árbol traqueo-bronquial permeable. No se observa foco de condensación ni nódulos de aspecto sospechoso. Superficie pleural y pericardio sin alteraciones. Corazón de tamaño normal. Grandes vasos mediastínicos de trayecto y calibre normal. Tronco de la arteria pulmonar mide 25 mm. No observo linfonodos mediastínicos mayores a 10 mm. Esqueleto torácico sin lesiones óseas traumáticas ni destructivas. Signos de tiroidectomía.

Impresión diagnóstica:
Estudio sin evidencia de diseminación torácica de primario conocido.